TC de tórax
Hallazgos: Vía aérea central permeable. No se observa focos de condensación ni nódulos sospechosos. Superficies pleurales sin alteraciones. Corazón de tamaño normal. No se observa derrame pericárdico. Grandes vasos mediastínicos de trayecto y calibre normales. Leve dilatación de arterias bronquiales desde la aorta descendente proximal hasta 3 mm. Tiroides aumentada de tamaño, de contornos lobulados, con nódulos hipodensos de hasta 15 mm. No se observan adenopatías mediastínicas, hiliares ni axilares. Tampoco hay evidencia de lesiones óseas traumáticas ni destructivas en el esqueleto torácico.
Impresión: Estudio sin evidencia diseminación de intratorácica del primario conocido. Bocio nodular.